Informe de TC de tórax

Hallazgos:
Aorta torácica elongada, con leve dilatación de la aorta descendente, que mide hasta 36 mm, sin cambios respecto estudio previo. No se identifican signos de disección aórtica. Algunas salientes de perfil en el arco aórtico y aorta descendente, de hasta 3 mm, que alcanzan la pared del vaso, sin realce parietal adyacente asociado. Persiste imagen hiperdensa parietal de la aorta descendente, algo menos perceptible que en el estudio previo, sin aumento de su tamaño, y de forma en semiluna. Arteria subclavia derecha elongada, con presencia de ateromatosis calcificada en el origen, que determina estenosis aproximadamente un 30%. Múltiples placas ateromatosas calcificadas y blandas en la aorta torácica, que predominan en el en el arco y aorta descendente. Leve dilatación del tronco de la arteria pulmonar, que mide hasta 33 mm aproximadamente. Resto de los grandes vasos mediastínicos, sin alteraciones evidentes. Leve cardiomegalia, de similares características No se observan adenopatías mediastínicas. Leve derrame pleural izquierdo. Algunas calcificaciones pleurales hacia ambas bases pulmonares. No se identifica derrame pericardico. No se identifican focos de condensación ni nódulos pulmonares de aspecto sospechoso. Engrosamiento bronquial subsegmentario en los segmentos basal lateral y posterior izquierdo, algunos con contenido hipodenso endoluminal. El resto del árbol traqueo-bronquial principal se encuentra permeable. Atelectasias segmentarias en los segmentos basal superior, posterior y lateral del lóbulo inferior izquierdo. Bandas atelectásicas subsegmentarias basales derechas. No se identifican lesiones óseas torácicas destructivas

Impresión:
Imagen hiperdensa en semiluna de la aorta descendente, menos perceptible que en estudio previo, sugerente de hematoma intramural sin cambios significativos y sin signos de complicación. Ateromatosis calcificada en aorta torácica, sin imágenes de disección aórtica. Imágenes sugerentes de úlceras penetrantes en el arco y aorta descendente, sin cambios significativos respecto a estudio previo Leve derrame pleural izquierdo. Engrosamiento bronquial subsegmentario en lóbulo inferior izquierdo, de probable origen inflamatorio - Infeccioso. Atelectasias en segmentos basales de lóbulo inferior izquierdo y bandas atelectásicas subsegmentarias basales a derecha. Leve cardiomegalia de similares características respecto estudio previo. Resto del examen sin cambios significativos